TC de tórax

Descripción de hallazgos:
Árbol traqueo-bronquial principal permeable. Se identifican escasas opacidades de relleno alveolar peribronquial, en lóbulos inferiores, asociado a alguna imágenes de impactación mucosa y pequeños focos en árbol en brote. Mínimo enfisema centrolobulillar en lóbulos superiores. Bandas atelectásicas bibasales. Superficies pleurales y pericardio sin alteraciones. Corazón aumentado de tamaño, con algunas calcificaciones valvulares aórticas. Grandes vasos mediastínicos de trayecto y calibre normales. Ateromatosis aórtica y de troncos supraaórticos. Tronco de arteria pulmonar de 30 mm, aumento de calibre de las ramas intrapulmonares especialmente hacia lóbulos superiores. Linfonodos prominentes paratraqueales superiores e inferiores derechos, menores a 10 mm. Esqueleto torácico sin lesiones traumáticas ni infiltrativas evidentes. Severa espondilosis dorsal.

Impresión:
Pequeños focos de relleno alveolar basales y elementos de bronquiolitis que pueden estar en contexto inflamatorio/infeccioso. Algunos signos de hipertensión pulmonar.